Tomografía computada de tórax
Hallazgos: Arbol traqueobronquial principal permeable, se observa un traqueocele en el aspecto posterior de su tercio medio. Engrosamiento bronquial difuso. Grandes vasos mediastínicos de trayecto y calibre conservado. La aorta ascendente mide 33 mm y la descendente 24 mm. El tronco de la arteria pulmonar mide 25 mm. Bronquiectasias varicosas y quísticas bilaterales principalmente distribuidas en lóbulo superior derecho, lóbulo medio y língula, asociado a disminución de volumen en estos lóbulos con algunas calcificaciones parenquimatosas. Impactación mucosa de la vía aérea e imágenes de árbol en brote difusamente distribuidas. Focos de condensación de distribución en parches en ambos lóbulos superiores y lóbulo inferior izquierdo. Areas de atrapamiento aéreo en ambos lóbulos inferiores. Se observa engrosamiento pleural focal en el aspecto póstero-lateral del tercio superior del hemitórax izquierdo., no nodular. No se observa derrame pleural. Corazón de tamaño normal. No se observa derrame pericárdico. Se observan adenopatías mediastínicas e hiliares, que miden hasta 11 mm.
Impresión: Bronquiectasias bilaterales asociado a atelectasia parcial en lóbulo superior derecho, lóbulo medio y língula. Signos de bronquiolitis infecciosa y focos de condensación bilaterales. En el diagnóstico etiiológico se sugiere considerar enfemedad por micobacterias no tuberculosa (MAC).